Hallazgos:
Buena representación del tronco y ramas de la arteria pulmonar, no se observa imagen de tromboembolismo. Defecto de lleno central subsegmentario del segmento basal anterior del lóbulo inferior derecho, que se resuelve en adquisición más tardías, que corresponde a artefacto de flujo. Tronco de la arteria pulmonar de 20 mm de diámetro. Aumento de tamaño de cámaras cardíacas derechas. Grandes vasos mediastínicos sin alteraciones. Múltiples linfonodos mediastínicos e hiliares calcificados. Superficies pleurales y pericardio sin alteraciones. Árbol traqueo-bronquial principal permeable. Engrosamiento bronquial difuso y tapones mucosos. Pulmones hipo insuflados, sin imágenes de condensación ni nódulos. Disminución de la mineralización ósea del esqueleto torácico. Fracturas por aplastamiento de cuerpos vertebrales dorsales.

Impresión diagnóstica:
Sin evidencia de tromboembolismo pulmonar. Resto del examen sin cambios.